Tomografía computada de tórax
Hallazgos: Tráquea y bronquios principales permeables, de calibre normal. Se observa patrón reticulado irregular de predominio basal y subpleural bilateral asociado a bronquiectasias por tracción y vidrio esmerilado, de mayor cuantía que en estudio previo. Sin patrón en panal de abeja. No se observa condensación, derrame pleural ni neumotórax. No se observa linfonodos mediastínicos mayores de 10 mm. Corazón de tamaño normal. Sin derrame pleural. Grandes vasos mediastínicos de trayecto y calibre normal. Cambios degenerativos en columna vertebral. Esqueleto torácico sin alteraciones.
Impresión diagnóstica: Hallazgos compatibles con enfermedad intersticial difusa, considerar como diagnóstico diferencial UIP versus NSIP fibrosa. Signos de progresión de su enfermedad al comparar con estudio previo.